TC DE TÓRAX
DESCRIPCIÓN DE HALLAZGOS: Árbol tráqueo-bronquial principal permeable. Aorta descendente dilatada, alcanzan do un diámetro máximo en su tercio proximal, de 4,7 cm. A este nivel roximal se observa una densidad lineal con una calcificación puntiforme, que impresiona corresponder a la íntima desplazada, quedando un lumen verdadero de aproximadamente 1,3 cm de diámetro. Placa calcificada en el tronco arterial braquiocefalico derecho y en el arco aortico. Nodulo periferico de 6 mm de diámetro en el segmento medial del lobulo medio, adyacente a la cisura. Nodulo de 2,6 mm en el segmento lateral del lobulo inferior izquierdo No se observa derrame pleural. No se observa linfonodos mediastínicos aumentados de tamaño. Corazón de tamaño normal. Calcificaciones en arterias coronarias (descendente anterior).
IMPRESIÓN: Los hallazgos descritos son compatibles aneurisma disecante de la aorta descendente. Para una mejor caracterizacion de ésta, puede complementarse el estudio con resonancia magnética o AngioTAC de tórax. Ateromatosis calcica aortica y coronaria. Pequeños nodulos pulmonares de naturaleza indeterminada-